Hallazgos:
Árbol tráqueo-bronquial principal permeable. Grandes vasos mediastínicos de trayecto y calibre normal, con algunas placas de ateroma calcificadas en vasos supra aorticos. Fina densidad lineal basal izquierda, de aspecto atelectásico. No se observa derrame pleural. No se observa linfonodos mediastínicos aumentados de tamaño. Corazón de tamaño normal, con placas calcicas parietales en arterias coronarias. Aumento de tamaño de la glándula tiroides con nódulos hipodensos bilaterales, el mayor a derecha de 14 mm.

Impresión:
Fina densidad lineal basal izquierda, de aspecto atelectásico. Leve ateromatosis calcica de vasos supra aorticos y arterias coronarias. Bocio difuso multinodular.